HALLAZGOS:
Árbol traqueo-bronquial principal permeable. Opacidades en vidrio esmerilado de predominio peribronquial en LSI, no visualizadas en examen previo. En el presente control han disminuido las opacidades en vidrio esmerilado existentes en el segmento superior del LID. Condensaciones atelectásicas en segmentos basales posteriores de lóbulos inferiores, mayores que en examen previo. Persiste sin cambios la imagen quística de 25 mm en el segmento superior del LID. Nódulos pulmonares bilaterales, sin cambios respecto examen previo. Leve derrame pleural bilateral, similar a examen previo. Corazón de tamaño normal. Leve cantidad de líquido pericárdico, similar a examen previo. Grandes vasos mediastínicos de trayecto y calibre normales. Leve ateromatosis cálcica aórtica. Catéter venoso central subclavio derecho con su extremo en vena cava superior. Linfonodos mediastínicos de tamaño conservado. Esqueleto torácico con alteración difusa, concordante con el diagnóstico de referencia.

IMPRESIÓN:
Condensaciones atelectásicas en lóbulos inferiores y opacidades en vidrio esmerilado en el LSI, que puede ser de origen infeccioso. Derrame pleural bilateral. Resto del examen sin cambios significativos respecto a control previo.